Tomografía computada de tórax

Descripción de hallazgos:
Árbol traqueo-bronquial principal permeable. Persiste discreta dilatación bronquial en el segmento medial del lóbulo medio. Nódulo de 4 mm en el segmento medial del lóbulo medio (imagen 162), sin cambio significativo. Nódulos calcificados de aspecto benigno en língula (imagen 181). Dos pequeños nódulos paracisurales derechos calcificados, de aspecto benigno, sin cambios. No se observa focos de condensación. No se observa derrame pleural. Grandes vasos mediastínicos permeables y de calibre conservado. Placas de ateroma calcificadas aorticas y placa hipodensa en el arco aórtico sin cambios. Corazón de tamaño normal. No se observa derrame pericárdico. Dos nódulos adyacentes a la vena cava inferior y el esófago, actualmente se observan de menor tamaño y parcialmente calcificados. Esqueleto torácico sin lesiones traumáticas ni infiltrativas evidentes. Reservorio subcutáneo pectoral derecho con catéter con extremo distal en aurícula derecha.

Impresión:
Pequeños nódulos pulmonares sin variaciones. Nódulos paraesofágicos derechos de menor tamaño que en examen previo y parcialmente calcificados. Bronquiectasias aisladas en lóbulo medio, sin cambios.